Tomografía computada de tórax

Hallazgos:
Árbol traqueo-bronquial principal permeable. Atelectasia subsegmentaria basal izquierda. Nódulo sólido subpleural de 4 mm en segmento superior del lóbulo inferior derecho (imagen 58, serie 2). No se observa imágenes de condensación. Superficies pleurales y mediastínicas sin alteraciones. Corazón de tamaño normal. Grandes vasos mediastínicos de calibre y trayecto normal. No se observan linfonodos mediastínicos aumentados de tamaño. Esqueleto torácico sin evidencias de traumatismos ni lesiones infiltrativas evidentes.

Impresión:
Nódulo pulmonar de carácter inespecífico. Atelectasia subsegmentaria basal izquierda.